INFORME DE TC DE TÓRAX
DESCRIPCIÓN DE HALLAZGOS: Vía aérea central permeable. Impactaciones mucosas en bronquiolos subsegmentarios basales izquierdos. Han aparecido pequeños focos peribroncovasculares en vidrio esmerilado en el segmento basal lateral del lóbulo inferior izquierdo. Se han resuelto las opacidades en vidrio esmerilado de lóbulos medio e inferior derecho. Persiste sin cambios la pequeña opacidad peribronquiolar de 3 mm en segmento superior del lóbulo inferior izquierdo (imagen 137). Leve enfisema pulmonar paraseptal. Pleura y pericardio sin alteraciones. Corazón de tamaño normal. Grandes vasos mediastínicos de calibre normal. Placas de ateroma aórticas y de troncos supraaórticos. No identifico linfonodos mediastínicos aumentados de tamaño No se observa lesiones óseas destructivas. Cambios degenerativos multisegmentarios dorsales. Reservorio de quimioterapia en el espesor del tejido subcutáneo pectoral derecho, con extremo de catéter en la unión cavo atrial. Masa con densidad adiposa en el músculo deltoides derecho, sin cambios. Pequeños nódulos hipodensos tiroideos bilaterales.
IMPRESIÓN: Sin evidencia de diseminación torácica. Resolución de los focos en vidrio esmerilado pulmonares derechos y aparición de nuevos en el lóbulo inferior izquierdo, de aspecto inflamatorio. Resto sin cambios.